Descripción de hallazgos:
Árbol tráqueo-bronquial principal permeable. Grandes vasos mediastínicos de trayecto y calibre normal. Pulmones bien insuflados, sin sombras de condensación. Nódulo de 2.4 mm en el segmento apical del lóbulo superior derecho. Nódulo de 4 mm en el segmento lingular inferior. Nódulos calcificados de 2.4 mm en relación a la cisura y en el segmento lingular. Banda atelectásica subsegmentaria basal derecha. No se observa derrame pleural. No se observa linfonodos mediastínicos aumentados de tamaño. Corazón de tamaño normal.

Impresión diagnóstica:
Nódulos pulmonares en los segmentos apical del lóbulo superior derecho y lingular, de características indeterminadas. Nódulos pulmonares calcificados de características benignas.